TC DE TÓRAX

Antecedentes clínicos de sepsis foco respiratorio. Neumonía grave por influenza. Se dispone de tomografía computada previa del 15 de junio la 1019 para comparar. Hallazgos. Tráquea y calibre normal, desviada hacia la a derecha. Árbol traqueobronquial permeable. Focos parcheados de vidrio esmerilado asociado engrosamiento intersticial periférico bilateral, de predominio perihiliar bilateral. Pequeños focos de condensación en lóbulo superior derecho, lóbulo medio y lóbulo inferior derechos. Quiste pulmonar aislado de la del lóbulo inferior derecho de 10 mm. No se observa derrame pleural. Corazón aumentado de tamaño, con 51 mm de diámetro ventricular izquierdo. Arteria pulmonar de calibre normal. Hipertrofia lipomatosa del septo interauricular como variante. Aorta de calibre normal, con placas de ateroma parcialmente calcificada las paredes. Troncos vasculares supraaórticos elongados, permeables. No se identifican adenopatías en mediastino. No se observan lesiones óseas destructivas. Cambio degenerativo, desviación dextroconvexa y de acentuación de la cifosis dorsal. Secuelas de fracturas antiguas costales derechas. Granulomas calcificados esplénicos.

IMPRESIÓN:
Hallazgos compatibles con neumonía multifocal en evolución. Leve cardiomegalia a expensas de cavidades izquierdas. Ateromatosis aórtica.